Descripción de hallazgos: Aorta torácica de trayecto y calibre conservados en todos sus segmentos. Presenta un calibre máximo en aorta ascendente de hasta 36 mm, sin cambios. Persiste sin cambios significativos de tamaño ni extensión el engrosamiento parietal aórtico de la porción descendente, predominantemente excéntrico y continuo, con un grosor máximo de 8 mm. con características de hematoma intramural, en segmento descendente torácico con distal se reconoce una diminuta colección de contraste el espesor del hematoma, de unos 3 mm, con características un pequeño seudoaneurisma de rama intercostal. Tenue realce lineal de la pared aórtica externo al hematoma descrito, sin cambios. No se identifican flaps de disección ni estenosis. Los vasos supraaórticos son de calibre y trayecto conservados, no identificando engrosamiento parietal. Tronco de la arteria pulmonar de 27 mm de diámetro. Leve derrame pleural izquierdo, de densidad líquida, sin variación significativa. Pericardio sin alteraciones. Atelectasias subsegmentarias de segmentos basales posteriores de los lóbulos inferiores y lingular, sin cambios. Resto del estudio sin cambios.
Impresión diagnóstica: Síndrome aórtico agudo tipo hematoma intramural Standford B, sin variaciones significativas respecto a estudio previo. El tenue realce de la pared aórtica externo al hematoma sugiere un proceso inflamatorio (más probablemente vasculitis de células gigantes) de base. Leve derrame pleural izquierdo, sin cambios. Atelectasias bibasales.